Hallazgos:
Tronco de la arteria pulmonar adecuadamente contrastado y permeable, mide aprox 20 mm. No se observan defectos de llene compatibles con trombos en ramas principales y segmentarias. Corazón de tamaño normal, sin trombos intracavitarios. Aorta permeable y de calibre normal, con placas de ateroma mixtas en su pared. Árbol traqueobronquial principal permeable y de calibre normal. Hipoinsuflación pulmonar. Bronquiectasias en el segmento superior del lóbulo inferior derecho. Nódulo pulmonar subpleural de 5 mm en el segmento superior del lóbulo inferior derecho. No se observan linfonodos aumentados de tamaño. En los segmento visibles del abdomen se observa dilatación de vía biliar intra y extrahepática (mide aprox 11 mm a nivel del colédoco intrapancreático), sin un factor obstructivo evidente.

Impresión:
Examen negativo para TEP. Bronquiectasias lóbulo inferior derecho. Nódulo pulmonar derecho de aspecto indeterminado. Ateromatosis aórtica. Dilatación de la vía biliar intra y extrahepática, que se sugiere estudiar dirigidamente.